Tomografía computada de tórax

Hallazgos:
Grandes vasos mediastínicos de trayecto y calibre normal. Ateromatosis calcica aortica. Corazón de tamaño normal. Adenopatías mediastinicas de hasta 17 mm de diámetro mayor. Árbol tráqueo-bronquial principal permeable. Condensación del lobulo inferior derecho y segmento posterior del lobulo superior asociado a disminución de volumen, con áreas hipodensas en el segmento superior del lobulo inferior y posterior del Extenso derrame pleural derecho, con engrosamiento pleural, y algunas burbujas de gas en la porción no dependiente, con disposición que sugiere loculación. Leve derrame pleural izquierdo con atelectasias subsegmentarias. En el tejido celular subcutáneo adyacente a la areola derecha se observa una imagen nodular de 26 mm con densidad de partes blandas, de aspecto inespecifico.

Impresión:
Foco de condensación comprometiendo lobulo superior e inferior derechos con áreas sugerentes de abscedación. Extenso derrame pleural derecho loculado con características de empiema. Leve derrame pleural izquierdo asociado a atelectasias subsegmentarias basales. Adenopatías mediastinicas. Nódulo subcutáneo pectoral derecho.